Informe de TC de tórax
Descripción de hallazgos: Tubo de drenaje ingresando por tercio medio hemitórax derecho, con extremo distal relacionado con segmento superior del LID. Árbol tráqueo-bronquial principal de calibre normal. Oclusión del bronquio para el segmento superior del LID, asociado a atelectasia de este. Pulmones regularmente insuflados, sin nódulos evidentes. Se identifica derrame pleural derecha de densidad aumentada en fases no contrastadas, que no realza, asociada a leve neumotórax. Aorta torácica, troncos arteriales supra aórticos y arteria pulmonar de calibre normales y permeables. Corazón de tamaño normal, sin derrame pericardico. No se observa linfonodos mediastínicos mayores a 10 mm.
Impresión: Hallazgos compatibles con hemoneumotórax derecho, con drenaje pleural in situ.